Informe de TC de tórax

Hallazgos:
Examen técnicamente adecuado, con buena opacificación de la arteria pulmonar y sus ramas. Persiste fina banda lineal endoluminal en la arteria para el lóbulo inferior derecho y segmentaria en el lóbulo medio, sin cambios respecto al 2012. Cámaras cardiacas de tamaño normal, sin desviación de septo y con relación VD/VI menor a 1. El tronco de la arteria pulmonar mide 32 mm, la arteria pulmonar derecha mide 30 mm y la izquierda 27 mm, de diámetro mayor respectivamente. Placas de ateroma mixtas aórticas y de los troncos supraaórticos; destacan placas hipodensas con dos ulceraciones a nivel del tercio superior de la aorta descendente (inmediatamente posterior al origen de los troncos supra aórticos) una de 6 mm de diámetro y 2.6 mm de profundidad hacia lateral izquierdo y otra de 4 mm y 2.5 mm de profundidad hacia superior. Ateromatosis cálcica coronaria. El resto de los grandes vasos mediastínicos sin alteraciones. Linfonodos para aórticos, sub aórticos y pre traqueales prominentes, hasta 11 mm de diámetro menor. No se observa derrame pleural significativo. Mínimo derrame pericárdico. Árbol traqueo-bronquial principal permeable. Pulmones regularmente insuflados. Moderado enfisema parasepal y centrolobulillar, predominantemente en lóbulos superiores, que ha aumentado respecto a examen previo. Existen algunas áreas de atenuación en mosaico, especialmente en los lóbulos inferiores. Imagen de aspecto cicatricial apical izquierda. Bandas atelectásicas basales derechas. Se observa engrosamiento septal intralobulillar, de predominio periférico y mayor a izquierda asociado a pequeños focos de condensación periféricos a izquierda, mal definidos, que tienden a confluir. La hernia diafragmática posteroinferior derecha, descrita previamente, ha aumentado de tamaño, actualmente conteniendo parte del cuerpo y antro gástrico, determinando que el estómago se encuentre rotado en su eje cardiopilórico, sin signos de compromiso vascular. Esófago y estómago sobredistendidos en todas sus porciones, ambos con contenido líquido. Esqueleto torácico sin lesiones traumáticas ni infiltrativas evidentes. Cambios degenerativos de la columna cervico-dorso-lumbar. Lesiones hipodensas renales izquierdas, probablemente quistes.

Impresión diagnóstica:
Examen negativo para tromboembolismo pulmonar agudo. Signos sugerentes de TEP crónico, ya descritos previamente. Signos de hipertensión pulmonar. Ateromatosis mixta aórtica y de los troncos supraaórticos. Ateromatosis cálcica coronaria. Placas ateromatosas hipodensas de la aorta descendente, con pequeñas ulceraciones, no complicadas. Moderado enfisema paraseptal y centrolobulillar, mayor que examen del 2012. Focos de condensación en la periferia del pulmón izquierdo, inespecíficos. Correlacionar con antecedentes clínicos. Hernia posteroinferior derecha, con vólvulo gástrico organoaxial y sobredistensión gástrica.